TC DE TÓRAX
HALLAZGOS: Contraste adecuado de la arteria pulmonar y sus ramas, no se observaron defectos de llenado compatibles con trombos. Tronco de la arteria pulmonar de calibre normal. Corazón de tamaño normal, no se observa derrame pericárdico. Calcificaciones en arterias coronarias. Aorta permeable de calibre normal, con placas de ateroma parietales. No se observa derrame pleural ni adenopatías. Pequeña hernia hiatal por deslizamiento. Vía aérea principal permeable. No se observa focos de condensación ni nódulos pulmonares de carácter sospechoso. Sin lesiones óseas de aspecto agresivo.
IMPRESIÓN DIAGNÓSTICA: Sin evidencias de tromboembolismo pulmonar. Ateromatosis aortocoronaria. Hernia hiatal.